Informe de TC de tórax

Hallazgos:
Tráquea y bronquios principales permeables y de calibre normal. En el parénquima no se observa focos de condensación ni nódulos. Superficies pleurales normales. Grandes vasos de configuración y calibre conservado. No se observa linfonodos hiliares o mediastínicos aumentados de tamaño. Remanente tímico de aspecto normal para la edad de la paciente.

Impresión:
Examen sin hallazgos patológicos definidos.